Informe de TC de tórax

Hallazgos:
Árbol traqueo-bronquial principal permeable. No se observan imágenes de condensación. En el segmento apical del lóbulo superior derecho se ha hecho evidente masa sólida de 24 x 16 mm sin calcificaciones ni tejido adiposo, de bordes lobulados. Engrosamiento de septos interlobulillares de contorno liso y bien definido en el lóbulo superior derecho. Se observan nódulos en el lóbulo superior derecho, el mayor de ellos de 5 mm (125), lóbulo inferior derecho de 4 mm (147), en el lóbulo superior izquierdo el mayor de ellos de 7 mm (152) y el lóbulo inferior izquierdo 7 mm (152). Superficies pleurales y pericardio sin alteraciones. Corazón de tamaño normal. Grandes vasos mediastínicos de calibre y trayecto conservado. Se observan adenopatías paratraqueales altas, bajas, paraaórticas, subaórticas, hiliares, interlobares y paraesofágicas de hasta 17 mm. Adenopatías hiliares derechas que rodean estructuras vasculares, disminuyen de calibre la arteria para el lóbulo superior derecho y levemente el calibre del bronquio intermediario. Adenopatías cervicales inferiores bilaterales de hasta 16 mm de diámetro. Lesión osteolítica de cuerpo vertebral de T10 y fractura de apófisis transversa de una vértebra inmediatamente superior. Nódulo tiroideo izquierdo.

Impresión:
Nódulo de aspecto neoplásico en el segmento apical del lóbulo superior derecho, asociado múltiples pequeños nódulos sólidos bilaterales, que impresionan diseminación secundaria. Engrosamiento de septos interlobulillares en el lóbulo superior derecho que puede corresponder a diseminación hematógena o bloqueo linfático. Adenopatías hiliares y mediastínicas bilaterales. Adenopatías cervicales inferiores. Metástasis ósea.